TC de tórax
Hallazgos: Árbol traqueo-bronquial principal permeable. En el presente control se observan opacidades lineales gruesas irregulares, áreas de retículo intralobulillar, bronquiectasias y bronquiolectasias por tracción en algunas zonas donde existían focos de consolidación, especialmente región central de los lóbulos inferiores. No se visualizan nuevas áreas de consolidación. No se observa derrame pleural. Corazón de tamaño normal. Aorta de aspecto normal, arteria pulmonar dilatada a 3,2 cm. Ateromatosis cálcica aórtica y de arterias coronarias. Linfonodos mediastínicos levemente aumentados de tamaño, menor que en examen previo. Esqueleto torácico sin alteraciones significativas.
Impresión: Enfermedad pulmonar intersticial con patrón de neumonía organizada, actualmente con resolución de los focos de consolidación y predominio del componente fibroso.